Hallazgos: Árbol traqueo-bronquial principal permeable. Extensas opacidades en vidrio esmerilado en ambos pulmones, siendo más confluentes y con aspecto de relleno alveolar en los segmentos basales de los lóbulos inferiores. Engrosamiento septal interlobulillar en lóbulos superiores. Superficies pleurales y pericardio sin alteraciones. Corazón de tamaño normal. Ateromatosis de arterias coronarias. Tronco de la arteria pulmonar aumentado de calibre, mide 26 mm. Resto de los grandes vasos mediastínicos de trayecto y calibre normales. Adenopatía paratraqueal inferior derecha. Fractura antigua de la clavícula derecha.
Impresión diagnóstica: Opacidades en vidrio esmerilado extenso en ambos pulmones, con focos de relleno alveolar en ambos segmentos basales de los lóbulos inferiores. Considerar como primera etiología inflamatoria infecciosa. Aumento de calibre de la arteria pulmonar, pudiera corresponder a hipertensión pulmonar. Adenopatía paratraqueal derecha.